Informe de TC de tórax
Descripción de hallazgos: Se logra adecuado contraste a nivel de arteria pulmonar y ramas segmentarias. No se observan defectos de llene sugerentes de trombos. Arteria pulmonar a nivel de la bifurcación de calibre normal. Cámaras cardiacas de tamaño normal, sin desviación de septo y con relación VD/VI menor a 1. Árbol tráqueo-bronquial principal permeable. Signos de hipoventilación en ambas bases pulmonares. Resto de grandes vasos mediastínicos de trayecto y calibre normales. Placas de ateroma calcificadas en el arco aórtico. Pulmones sin imágenes de condensación ni nódulos sospechosos. Opacidades parcheadas en vidrio esmerilado periféricas bilaterales de predominio en las bases. Leve engrosamiento del intersticio axial peribroncovascular y de septos interlobulillares en ápices y bases. Opacidad en banda de aspecto atelectásico en la língula inferior. Derrame pleural laminar bilateral, mayor a izquierda. No se observa linfonodos mediastínicos aumentados de tamaño. Esqueleto óseo sin lesiones destructivas.
Impresión diagnóstica: Examen sin evidencia de tromboembolismo pulmonar. Leves signos de edema intersticial. Derrame pleural laminar bilateral.